TC de tórax

Descripción de hallazgos:
Tráquea y bronquios principales permeables. Persiste engrosamiento parietal bronquial en LSD. Vasos mediastínicos presentan trayecto y calibre conservados. Tronco de arteria pulmonar mide 26 mm. Calcificaciones parietales de en aorta, vasos supraaórticos y arterias coronarias. Persiste leve dilatación y defectos de llene hipodensos en ramas de arteria pulmonar para los segmentos basal lateral del LII y basales lateral y posterior del LID, descritos previamente. Masa solida espiculada, con realce heterogéneo, con retracciones pleuroparenquimatosas ubicada en el LSD, presenta iguales dimensiones que estudio previo (45 x 41 mm en proyección axial), sin cambios. Área subsolida adyacente a masa y al hilio derecho, sin cambios. Pequeños nódulos de 4mm bilaterales, sin cambios Leve enfisema pulmonar de predominio paraseptal. Persiste adenopatía hiliar derecha de 12 mm, no se observan otros linfonodos aumentados de tamaño en mediastino. Corazón de tamaño normal, no se observa derrame pericárdico. No se observa derrame pleural. Esqueleto torácico sin lesiones destructivas. Secuelas de fracturas costales posteriores a izquierda. Acuñamiento y esclerosis de plataforma superior de cuerpo vertebral de T6, más acentuada en este estudio. Quiste hepático de aspecto simple en segmento II, de 8 mm, sin cambios. Quistes renales bilaterales de hasta 50 mm, impresionan de aspecto simple. Nefrolitiasis bilateral no obstructiva.

Impresión:
Control de masa pulmonar del LSD, sin cambios. Pequeños nódulos pulmonares y adenopatías hiliares derechas, estables. Tromboembolismo pulmonar segmentario bilateral, sin signos de sobrecarga ventricular derecha, de similar magnitud que en estudio previo. Leve enfisema pulmonar. Ateromatosis aortocoronaria.